HALLAZGOS: Tubo endotraqueal bien posicionado. Vía venosa en aurícula derecha. Sonda enteral avanzada a abdomen. Remisión parcial de focos de condensación en segmentos posteriores de ambos lóbulos inferiores. Leve derrame pleural bilateral, de menor cuantía que en estudio previo. Vasos mediastínicos de calibre conservado. No se observan linfonodos mediastínicos, hiliares ni parietales aumentados de tamaño. Corazón de tamaño normal. No se observa derrame pericardico. Estructura ósea sin hallazgos significativos.
IMPRESIÓN: Leve derrame pleural bilateral, de menor cuantia que estudio previo, asociado a condensaciones atelectasica en regresion.